Hallazgos:
Árbol tráqueo-bronquial principal permeable. Tubo endotraqueal a menos de 2 cm de la carina. Grandes vasos mediastínicos de trayecto y calibre normal. Pulmones hipoinsuflados. Condensación atelectásica del LII. El pulmón derecho presenta múltiples opacidades mal definidas en vidrio esmerilado. Leve neumotórax izquierdo, parcialmente tabicado y organizado, con tubo de drenaje pleural ingresando por la región intercostal izquierda, el cual atraviesa el parénquima pulmonar, con su extremo distal en el LII. No se observa derrame pleural. No se observa linfonodos mediastínicos aumentados de tamaño. Corazón de tamaño aumentado, con electrodos de marcapasos en aurícula y ventrículo derechos. Marcapasos en la región pectoral izquierda. Sonda enteral en el lumen esofágico, con su extremo distal en abdomen.

Impresión:
Leve neumotórax izquierdo, parcialmente tabicado. Condensación atelectásica del LII. Opacidades pulmonares derechas de posible etiología infecciosa.